INFORME DE TC DE TÓRAX

HALLAZGOS:
Se logra adecuado contraste a nivel de arteria pulmonar y ramas segmentarias. Defectos de llene sugerentes de trombos a nivel de ambas arterias interlobares, ramas de segmentos basales de lóbulos inferiores, subsegmentaria del segmento apicoposterior, segmento medial del lóbulo medio y segmento anterior del lóbulo superior derecho. Arteria pulmonar a nivel de la bifurcación de calibre normal, mide 20mm. Cámaras cardiacas de tamaño normal, sin desviación de septo y con relación VD/VI menor a 1. Árbol tráqueo-bronquial principal permeable. Grandes vasos mediastínicos de trayecto y calibre normal. Pulmones bien insuflados, sin imágenes de condensación ni nódulos. No se observa derrame pleural. No se observa linfonodos mediastínicos mayores a 10mm.

IMPRESIÓN DIAGNÓSTICA:
Signos de tromboembolismo pulmonar en ambas arterias interlobares y ramas para segmentos descritos.